INFORME DE TC DE TÓRAX
ANTECEDENTES CLÍNICOS: Enfermedad pulmonar intersticial. Neumonía intersticial no específica versus neumonitis por hipersensibilidad.
DESCRIPCIÓN DE HALLAZGOS: Tráquea y bronquios permeables. Signos de progresión de la fibrosis de su enfermedad intersticial. Áreas de vidrio esmerilado ha evolucionado a un patrón lineal, bronquiectasias por tracción y en menor medida panalización, lo que más evidente en las regiones inferiores. No han aparecido focos de condensación, nódulos o signos de atrapamiento aéreo No se observa derrame pleural. Aorta torácica y arteria pulmonar de calibre conservado. Corazón sin cambios. Leve cantidad de líquido pericárdico. No se observan adenopatías hiliares o mediastínicas. Distensión del esófago, con líquido en su interior. Estructura ósea sin lesiones.
IMPRESIÓN DIAGNÓSTICA: Enfermedad pulmonar intersticial con signos de progresión de la fibrosis al comparar con estudios previos. El patrón es sugerente de una NSIP variedad fibrosa.